TC de tórax
Hallazgos: Tráquea y bronquios permeables, de calibre conservado. Escasas imágenes de enfisema pulmonar. Signos de enfermedad pulmonar intersticial fibrosa caracterizada por opacidades lineales irregulares, de predominio periférico asociado a bronquiectasias por tracción y leve panalización en las regiones inferiores. Predominio ápico basal de las alteraciones. Algunos focos de vidrio esmerilado peribronquial y relleno alveolar de distribución parchada. No se observa nódulos ni signos de atrapamiento aéreo. No se observa derrame pleura. Grandes vasos mediastínicos de trayecto y calibre conservado. Placas de ateroma en la pared aórtica, algunas de ellas ulceradas y aterosclerosis coronaria. Corazón de tamaño normal. Pericardio sin alteraciones. Linfonodos mediastínicos e hiliares levemente aumentados de tamaño. Pequeña hernia hiatal por deslizamiento.
Impresión diagnóstica: Signos de enfermedad pulmonar intersticial fibrosa. Leve enfisema pulmonar. Aterosclerosis aórtica y coronaria.